Tomografía computada de tórax
Hallazgos: Examen técnicamente adecuado, con buena opacificación de la arteria pulmonar y sus ramas. No se observan defectos de llene en el árbol arterial pulmonar compatible con trombos. El tronco de la arteria pulmonar mide hasta 25 mm de diámetro. Todas las cardiacas de tamaño aumentado, con relación VD-VI menor a 1. Existe predominio de crecimiento de aurículas. Grandes vasos mediastínicos sin alteraciones. La aorta ascendente mide 33 mm y la descendente 23 mm. Se observan calcificaciones parietales en la aorta en su arco y en aorta descendente. No se observan linfonodos mediastínicos aumentados de tamaño. Pericardio sin alteraciones. Derrame pleural bilateral leve a moderado. Árbol traqueo bronquial principal permeable. Opacidades en vidrio esmerilado en forma difusa en ambos campos pulmonares, de predominio en ambas bases, asociado a engrosamiento de la pared peribronquial de predominio hiliar bilateral y engrosamiento septal también de predominio basal sugerente de edema pulmonar. Condensaciones basales bilaterales de aspecto atelectásico. Calcificación de la válvula aórtica. Esqueleto torácico sin lesiones de significado patológico actual. Tiroides de estructura heterogénea.
Impresión: Examen sin evidencia de tromboembolismo pulmonar. Los hallazgos descritos en el parénquima pulmonar impresionan en el contexto de un edema pulmonar cardiogénico. Derrame pleural bilateral. Condensaciones basales de aspecto atelectásico. Cardiomegalia de predominio auricular.